Tomografía computada de tórax

Hallazgos:
Árbol tráqueo-bronquial principal permeable. Grandes vasos mediastínicos de trayecto normal, con extensas placas de ateroma calcificadas en aorta y vasos supraaórticos. Leve aumento de calibre de la aorta ascendente, mide 43 mm en la raiz. Ulcera en el origen del tronco arterial braquiocefálico. Leve enfisema paraseptal. En parénquima pulmonar se identifican múltiples focos de vidrio esmerilado y de condensación con broncograma aéreo de distribución peribroncovascular y periférica, las mayores en segmentos posterior del LSD, lóbulo medio y segmento anterior del lóbulo superior izquierdo asociadas a zonas focales de patrón reticular que sugiere algún grado de organización. Algunas de las condensaciones tienen morfología y contornos nodulares. Derrame pleural bilateral leve, mayor a derecha. Linfonodos mediastínicos aumentados de tamaño, el mayor de ellos subcarinal de 2 cm. Adenopatías hiliares derechas. Corazón aumentado de tamaño. Ateromatosis cálcica de arterias coronarias. Esqueleto toráxico sin alteraciones. Incidentalmente en cortes abdominales se observa colelitiasis y signos de nefropatía crónica bilateral.

Impresión diagnóstica:
Enfermedad pulmonar multifocal que plantea el diagnóstico diferencial entre neumonía organizada y enfermedad neoplásica. Derrame pleural bilateral leve. Adenopatías mediastínicas e hiliares derechas. Leve enfisema paraseptal. Cardiomegalia. Ateromatosis calcica aórtica, de vasos supraaórticos y arterias coronarias.